TC de tórax

Hallazgos:
Vía aérea principal permeable. No se observa focos de condensación. Ha aparecido una opacidad nodular focal de bordes mal definidos en el segmento basal posterior del lóbulo inferior derecho de aproximadamente 21 mm. Pequeños nódulos calcificados en el lóbulo superior derecho, benignos. Tenue opacidad periférica en vidrio esmerilado en el segmento anterior del lóbulo superior derecho, que ha permanecido estable desde 2012. No se observa derrame pleural. Grandes vasos mediastínicos permeables y de calibre normal. Escasas placas de ateroma hipodensas en aorta descendente. Corazón de tamaño normal. Calcificaciones en arterias coronarias. Mínima cantidad de líquido pericárdico. No se identifica adenopatías mediastínicas o hiliares. Esqueleto torácico sin lesiones destructivas.

Impresión diagnóstica:
Aparición de opacidad focal pulmonar en el lóbulo inferior derecho, de naturaleza indeterminada. Dado los antecedentes, pudiera corresponder a foco de neumonía organizada. Ateromatosis aortocoronaria.